TC de tórax
Hallazgos: Tubo traqueal a 15 mm de la carina. Tráquea y bronquios fuentes permeables. Engrosamiento bronquial a derecha y secreciones en segmentos basales del lóbulo inferior derecho. Opacidades en vidrio esmerilado peribronquiales en los segmentos anterior y posterior del lóbulo superior derecho y lóbulo medio. Focos de condensación en lóbulo medio y en los segmentos basales del lóbulo inferior derecho asociados a tenue halo en vidrio esmerilado. Atelectasias subsegmentarias en lóbulos superior, medio e inferior derechos e inferior izquierdo Leve derrame pleural derecho. No se observa neumotórax ni derrame pleural izquierdo. No se identifican adenopatías mediastínicas. Corazón de tamaño normal. No se observa derrame pericárdico. Grandes vasos mediastínicos sin alteraciones. Ateromatosis calcificada aortocoronaria y de vasos supraaórticos Nódulo tiroideo izquierdo hipodenso de 39 mm. Tubo traqueal bien posicionado. Catéter venoso central derecho con extremo distal en vena cava superior. Sonda enteral con extremo distal infradiafragmático. Incidentalmente se identifica dilatación de la vía biliar de hasta 14 mm. Enfermedad degenerativa y derrame articular glenohumeral bilateral. Calcificaciones periarticulares. Numerosas fracturas costales bilaterales no consolidadas. Fractura por aplastamiento de algunos cuerpos vertebrales.
Impresión: Engrosamiento bronquial derecho asociado a focos de condensación del lóbulo inferior derecho y medio y áreas en vidrio esmerilado de probable origen infeccioso. Derrame pleural derecho leve. Nódulo tiroideo izquierdo, se sugiere estudio dirigido una vez pasado el cuadro agudo actual. Ateromatosis aortocoronaria y de vasos supraaórticos. Dilatación de la vía biliar sin factor obstructivo evidente. Fracturas costales y de cuerpos vertebrales.